Tomografía computada de tórax

Hallazgos:
Arbol tráqueo-bronquial principal permeable. Atelectasia subsegmentaria basal derecha. Bronquiectasias centrales bilaterales. No se identifican focos de condensación. Masa pulmonar en el segmento anterior del LSI adyacente a estructuras bronco-vasculares segmentarias, de contornos espiculados y discreta tracción del parénquima adyacente, mide 38 mm. Se identifica un segundo nódulo adyacente al descrito, de 8 mm, en relación a un bronquio subsegmentario que sugiere diseminación endobronquial. Dos nódulos pulmonares sólidos derechos menores de 3 mm en el segmento lateral del LM (imagen 61) y segmento basal lateral (imagen 87). Imágenes lineales con patrón reticular fino focal en el segmento apical del lóbulo superior derecho sugerente de cambios fibróticos. No se observa derrame pleural. Pericardio sin alteraciones. Corazón aumentado de tamaño. Calcificaciones del anillo valvular aórtico. Grandes vasos mediastínicos de trayecto y calibre normales. Calcificaciones parietales de aorta y tronco supra-aórtico. Linfonodos mediastínicos discretamente aumentados de tamaño a nivel paratraqueal superior derecho, paratraqueal inferior izquierdo y subaórtico de hasta 7 mm. Lesión lítica del cuerpo vertebral de T5 con el aspecto de hemangioma. No se identifican otras lesiones óseas traumáticas ni infiltrativas evidentes. Hernias diafragmáticas bilaterales posteriores con contenido adiposo. Dispositivo marcapaso en región pectoral izquierda con electrodos con extremo distal en aurícula y ventrículo derechos.

Impresión:
Masa pulmonar de aspecto neoplásico en el lóbulo superior izquierdo asociado a nódulo satélite según lo descrito. Se sugiere considerar estudio histológico. Pequeños nódulos pulmonares derechos de naturaleza indeterminada. Ateromatosis de aorta y tronco supraaórtico.